TC DE TÓRAX
HALLAZGOS: Vía aérea principal permeable. No se observa focos de condensación. Ha aparecido un nódulo subsólido de 7 mm en el segmento basal lateral del lóbulo inferior derecho (imagen 185). No se observa derrame pleural. Finas imágenes lineales de aspecto residual en la base pulmonar derecha. Grandes vasos mediastínicos permeables y de calibre normal. Corazón de tamaño normal. No se observa adenopatías mediastínicas, hiliares o axilares. Esqueleto torácico sin lesiones traumáticas o infiltrativas.
IMPRESIÓN: Aparición de pequeño nódulo pulmonar en el lóbulo inferior derecho, subsólido, de naturaleza indeterminada.